Hallazgos:
Árbol traqueo-bronquial principal permeable. No se identifican imágenes de condensación ni nódulos sospechosos. Opacidad nodular de 5 mm paracisural izquierda y de morfología triangular en segmento superior del lóbulo inferior izquierdo (imagen 81), con las características de un linfonodo intrapulmonar. Superficies pleurales y pericardio sin alteraciones. Corazón de tamaño aumentado a expensas de cámaras izquierdas. Calcificaciones en vasos coronarios. Grandes vasos mediastínicos de calibre y trayecto conservados. En particular no se identifican placas parietales calcificadas en aorta ascendente. No se observan linfonodos mediastínicos aumentados de tamaño. Esqueleto torácico sin lesiones óseas traumáticas ni destructivas evidentes. Cambios degenerativos de la columna dorsal.

Impresión diagnóstica:
Ateromatosis coronaria. Cardiomegalia, con dilatación de cavidades izquierdas.